Hallazgos: Examen con artefactos de movimiento que degradan la calidad de la imagen. Se ha retirado el tubo endotraqueal. Árbol traqueo-bronquial principal permeable. Persiste leve engrosamiento bronquial difuso. No se identifican los focos de condensación observados en el estudio previo. Finas bandas atelectásicas bibasales y del lóbulo superior derecho. No se observa derrame pleural visualizado en estudio previo. Corazón de tamaño normal. Leve derrame pericárdico. Grandes vasos mediastínicos de trayecto normal. Ateromatosis cálcica aortocoronaria y de vasos supraaórticos. Arteria pulmonar aumentada de calibre, mide 32 mm. Catéter venoso central derecho con extremo distal en vena cava superior. No se observan linfonodos mediastínicos ni axilares aumentados de tamaño. Se ha retirado la sonda enteral. Pequeña hernia hiatal. Nódulo tiroideo izquierdo hipodenso de 40 mm. Enfermedad degenerativa y derrame articular glenohumeral bilateral mayor a derecha, con calcificaciones periarticulares, sin cambios significativos. Fracturas costales bilaterales no consolidadas. Fractura por aplastamiento de algunos cuerpos vertebrales dorsales.
Impresión diagnóstica: Resolución de los focos de condensación y del derrame pleural derecho. Leve derrame pericárdico. Leve aumentado de calibre de la arteria pulmonar. Ateromatosis aortocoronaria y de vasos supraaórticos. Nódulo tiroideo izquierdo. Fracturas costales y de cuerpos vertebrales.